Informe de TC de tórax
Hallazgos: Presencia con contenido hipodenso y burbujas en el lumen traqueal, compatible con secreciones. Aumento del derrame pleural izquierdo, sin signos de loculación. Se ha retirado el tubo de drenaje ubicado en el receso costofrénico izquierdo. Derrame pleural tabicado derecho de similar cuantía con respecto a examen previo. Disminución de las áreas de atenuación en vidrio esmerilado y de los tamaños de los focos de condensación en lóbulo inferior izquierdo y segmento ápico-posterior del lóbulo superior izquierdo con respecto a examen previo. Han aparecido áreas de atenuación en vidrio esmerilado y escasos focos de relleno alveolar en el lóbulo superior derecho. Engrosamiento septal bilateral en lóbulos superiores. Atelectasia parcial del lóbulo medio y en lóbulos inferiores. Corazón aumentado de tamaño. Calcificaciones coronarias. Aumento de calibre del tronco de la arteria pulmonar, mide 33 mm. Aorta de calibre normal. Ateromatosis cálcica aórtica. Linfonodos mediastínicos levemente aumentados de tamaño, sin cambios. Se ha instalado una vía venosa yugular derecha con extremo distal en vena cava superior. Vía venosa yugular izquierda con extremo en vena cava superior sin cambios. Alambres de cerclaje esternal sin cambios. Secuelas de fracturas costales derechas.
Impresión: Disminución de tamaño de focos de condensación en lóbulo superior e inferior izquierdos con respecto a examen previo. Vidrio esmerilado y escasas áreas de relleno alveolar en lóbulo superior derecho de reciente aparición, sugerentes de un proceso inflamatorio-infeccioso. Engrosamiento septal bilateral en lóbulos superiores, sugerentes de un proceso inflamatorio o congestivo. Aumento de tamaño del derrame pleural izquierdo. Derrame pleural tabicado derecho sin cambios. Resto del examen sin cambios significativos.